TC DE TÓRAX
HALLAZGOS: Árbol traqueobronquial principal permeable. Atelectasia cicatricial del lóbulo superior izquierdo asociada a calcificaciones parenquimatosas, y aumento de la transparencia del lóbulo inferior izquierdo. En segmento superior del lóbulo inferior izquierdo, se observa a atelectasia retráctil, con algunas calcificaciones y bronquios dilatados asociados. Opacidades reticulares subpleurales posteriores en lóbulo inferior derecho, que impresionan hipo ventilatorias. Pericardio sin alteraciones. Corazón de tamaño normal. Grandes vasos mediastínicos de calibre y trayecto normales. Leve hipertrofia de arterias bronquiales. No se observan linfonodos mediastínicos aumentados de tamaño. Esqueleto torácico sin lesiones traumáticas infiltrativas evidentes.
IMPRESIÓN DIAGNÓSTICA: Estudio sin evidencia de diseminación torácica de primario conocido. Atelectasia cicatricial parcial del lóbulo superior izquierdo, cicatriz parenquimatosa en lóbulo inferior izquierdo, probablemente en contexto de enfermedad granulomatosa antigua.